Descripción de hallazgos:
Se obtiene adecuado contraste de arteria pulmonar y sus ramas. No se observan imágenes sugerentes de émbolos hasta el nivel segmentario. Árbol tráqueo-bronquial principal permeable. Grandes vasos mediastínicos de trayecto y calibre normal. Tronco de arteria pulmonar de calibre normal, mide 27 mm. Pulmones bien insuflados. Engrosamiento del intersticio axial bilateral y de las cisuras, con foco de condensación basal derecho periférico, sin broncograma aéreo. Moderado derrame pleural derecho. No se identifican linfonodos mediastínicos aumentados de tamaño. Corazón de tamaño normal. No se observa derrame pericárdico. Remanente tímico prominente.

Impresión diagnóstica:
Examen sin evidencias de tromboembolismo pulmonar. Signos sugerentes de edema del intersticio axial. Foco de condensación basal derecho, cuyos diagnósticos diferenciales principales son neumonía v/s infarto. Moderado derrame pleural derecho.